TOMOGRAFÍA COMPUTADA DE TÓRAX

HALLAZGOS:
Signos de enfermedad pulmonar intersticial fibrosa, sin cambios significativos al comparar con estudio anterior. No se han agregado focos de condensación o nódulos. Aumento de calibre del tronco de la arteria pulmonar, mide 34 mm. Linfonodos mediastínicos levemente aumentados de tamaño. Corazón sin variaciones. Dilatación esofágica, con contenido aéreo y líquido en su interior.

IMPRESIÓN DIAGNÓSTICA:
Enfermedad pulmonar intersticial fibrosa, secundaria a colagenopatía, sin cambios significativos. Signos de hipertensión pulmonar. Dilatación esofágica.